HALLAZGOS: Examen técnicamente adecuado, con buena opacificación de la arteria pulmonar y sus ramas. No se observan defectos de llene en el árbol arterial pulmonar compatibles con trombos. Tronco de la arteria pulmonar de 27 mm de diámetro. Cámaras cardíacas de tamaño conservado, con relación VD/VI < 1. Grandes vasos mediastínicos sin alteraciones. Placas de ateroma calcificadas en aorta, arteria subclavia izquierda y en el tronco arterial braquiocefálico derecho. Superficies pleurales y pericardio sin alteraciones. Árbol tráqueo-bronquial principal permeable. Opacidades periféricas en el segmento posterior del LSD, segmento superior de LID y segmento basal lateral del lóbulo inferior derecho, asociado a algunas densidades lineales e irregulares periféricas. Linfonodos prevasculares, paratraqueales superiores e inferiores, paraaórticos, aortopulmonares, subcarinales e hiliares bilaterales aumentados de tamaño. Bazo de tamaño aumentado, mide hasta 15 cm en el plano axial, con múltiples lesiones parenquimatosas hipovasculares menores a 10 mm. Hígado de aspecto esteatósico,. Riñones disminuídos de tamaño, con múltiples imágenes de aspecto quístico, algunas de ellas con calcificaciones en su pared. Esqueleto torácico sin lesiones traumáticas ni infiltrativas evidentes.
IMPRESIÓN DIAGNÓSTICA: Examen sin evidencias de tromboembolismo pulmonar. Linfonodos mediastínicos e hiliares aumentados de tamaño. Opacidades pulmonares periféricas derechas de aspecto inespecífico. Esplenomegalia asociada a lesiones focales hipovasculares esplénicas. Atrofia renal bilateral con presencia de quistes, algunos con calcificaciones parietales. Ateromatosis de la aorta y de vasos supraaórticos.